Informe de TC de tórax
Descripción de hallazgos: Árbol traqueo-bronquial principal permeable. Opacidades nodulares de contornos espiculados de hasta 14 mm, algunos de ellos con broncograma aereo y retracción del parénquima adyacente, de distribución al azar, de predominio periférico y lóbulos inferiores. No se identifican focos de condensación. No se observa derrame pleural. Pericardio sin alteraciones. Corazón de tamaño normal. Grandes vasos mediastínicos de calibre y trayecto normales. No se observan linfonodos mediastínicos aumentados de tamaño. No se identifican lesiones óseas de aspecto agresivo. Reservorio de quimioterapia subcutáneo subclavicular izquierdo, con extremo distal de catéter en vena innominada.
Impresión: Imágenes nodulares pulmonares bilaterales compatibles con implantes secundarios. /addendum 6/3/2015 Addendum done by: JAJ Addendum: A petición del medico tratante se revisa nuevamente las imágenes para su comparación con examen previo del extrasistema con fecha del 24-02-2015. La mayoría de los nódulos pulmonares han disminuido de tamaño y algunos de ellos se han cavitado. A modo de ejemplo la opacidad nodular de 14 mm descrita en el presente estudio, previamente correspondía a un nódulo de 30 mm.